TC DE TÓRAX
HALLAZGOS: Vía aérea principal permeable. No se observan focos de condensación. El nódulo sólido de la región central de los segmentos basales del LII, ha disminuido de tamaño, mide 9 mm y medía 11 mm. Los pequeños nódulos pulmonares bilaterales no han variado significativamente de tamaño. No han aparecido nuevos nódulos. No se observa derrame pleural. Grandes vasos mediastínicos permeables. Como variante anatómica, la arteria subclavia derecha tiene origen aberrante con curso retroesofágico. Corazón de tamaño conservado. Linfonodos mediastínicos de tamaño normal. Los linfonodos hiliares izquierdos también han disminuido de tamaño, miden 10 y 9 mm y medían 16 y 11 mm, respectivamente. Tiroides heterogénea, con algunas calcificaciones. Esqueleto torácico sin lesiones destructivas.
IMPRESIÓN: Disminución de tamaño del nódulo central del LII y de las adenopatías hiliares izquierdas. Resto del estudio sin variaciones significativas.